TC DE TÓRAX

ANTECEDENTES CLÍNICOS:
Cáncer de páncreas operado. Se dispone de exámenes previos para comparar el ultimo del 18-02-19.

HALLAZGOS:
Vía aérea principal permeable. No se observan focos de condensación. Nódulos sólidos de 5 mm en el segmento basal lateral del lóbulo inferior derecho (imagen 200), subpleural de 4 mm en el segmento basal posterior del lóbulo inferior derecho (imagen 215) y de 4 mm en el segmento basal antero-medial del lóbulo inferior izquierdo (imagen 163) sin cambios respecto a estudio previo. Atelectasias subsegmentarias bibasales. Leve enfisema pulmonar paraseptal y trazas de enfisema centroacinar. Superficie pleural y pericardio sin alteraciones. Grandes vasos mediastínicos de calibre trayecto normales. Ateromatosis cálcica de la aorta y vasos coronarios, con placas hipodensas ulceradas en la aorta descendente, similar a estudio previo. Corazón de tamaño normal. No se observa linfonodos mediastínicos aumentadas de tamaño. Acuñamiento del cuerpo vertebral T6, sin variaciones. Nódulo hipodenso tiroideo izquierdo de similar tamaño al previo.

IMPRESIÓN:
Los nódulos pulmonares no poseen cambios respecto a previo. Ateromatosis cálcica de la aorta y vasos coronarios, con placas ulceradas en aorta descendente. Leve enfisema paraseptal y trazas de centroacinar.